Hallazgos: Arbol traqueo-bronquial principal permeable, con atelectasia completa del LID y parcial del lóbulo medio y LSD. Lesión pulmonar masiforme infiltrativa, de aspecto neoplásico con reemplazo de gran parte del LID, que se observa desde el aspecto inferior bronquio para el lóbulo inferior derecho. Sus límites se confunden con el parénquima atelectásico, mide 6.4 x 4.9 cm aprox. La lesión se extiende a la región hiliar derecha, rodeando los bronquios y vasos centrales, en mayor medida los inferiores, alcanzando el mediastino hasta la carina. En el resto del parénquima se identifican múltiples imágenes nodulares sólidas de distribución al azar, bilaterales, de hasta 15 mm. Gran parte de ellas se observan cavitadas. Extenso derrame pleural derecho. No se identifican engrosamientos nodulares de la pleura. Imagen quística aislada en el segmento basal anterior del lóbulo inferior izquierdo, de 5,5 mm. El tronco de la arteria pulmonar mide 26 mm. Discreta estenosis de la arteria pulmonar para el lóbulo superior derecho y arteria interlobar derecha secundaria a compresión extrínseca a nivel del hilio. Resto de grandes vasos mediastínicos de calibre y trayecto habituales. No se identifica desarrollo de circulación colateral evidente. Calcificaciones parietales aórticas. Corazón de tamaño normal. Leve derrame pericárdico. Tiroides discretamente aumentada de tamaño, con nódulo en el lóbulo tiroideo izquierdo de hasta 22 mm de diámetro mayor. Adenopatías mediastínicas bilaterales y adenopatías hiliares izquierdas. Las adenopatías hiliares derechas se confunden con la infiltración tumoral central. No se identifican lesiones óseas de aspecto agresivo. Fracturas costales antiguas bilaterales.
Impresión diagnóstica: Lesión sólida infiltrativa en el LID asociado a atelectasia completa del lóbulo inferior derecho y parcial del lóbulo medio y superior derecho, con signos de infiltración de las estructuras hiliares y del mediastino. Adenopatías mediastínicas e hiliares bilaterales. Metástasis pulmonares bilaterales. Extenso derrame pleural derecho.